Tomografía computada de tórax

Hallazgos:
Tráquea troncos principales permeables. No se observan focos de condensación pulmonar. Nódulos pulmonares bilaterales, de 3 mm en el segmento lateral del lóbulo superior derecho (imagen 89), otro en el segmento basal anteromedial del lóbulo inferior izquierdo, de 2 mm (imagen 152) y otro en el segmento basal posterior del lóbulo inferior izquierdo, de 3 mm (imagen 161). Trazas de enfisema centrolobulillar. Atelectasia subsegmentaria lingular, con algunas calcificaciones en su espesor, inespecífica. Pleura y pericardio sin alteraciones. Grandes vasos mediastínicos de trayecto calibre normal. Corazón de tamaño normal. No se observan linfonodos mediastínicos ni hiliares aumentados de tamaño. No se observan lesiones óseas traumáticas ni de aspecto agresivo.

Impresión diagnóstica:
Nódulos pulmonares bilaterales, de aspecto indeterminado. Trazas de enfisema centrolobulillar. Atelectasia subsegmentaria del lóbulo superior izquierdo, con calcificaciones en su espesor, inespecífica.